Hallazgos:
Árbol tráqueo-bronquial principal permeable. No se observa imágenes de condensación. Nódulo sólido de 3 mm ubicado en la periferia del LM (imagen 162), sin variaciones de tamaño. Imagen aislada de enfisema centrolobulillar en el LSI. Superficie pleural y pericardio sin alteraciones. Corazón de tamaño normal. Grandes vasos mediastínicos de calibre y trayecto normales. No se identifica linfonodos mediastínicos aumentados de tamaño. No se identifica lesiones óseas traumáticas ni destructivas. Foco esclerótico con caracteres de enostosis en el arco posterior de la séptima costilla derecha, sin cambios. Secuela de fractura en el segundo arco costal derecho. Reservorio de quimioterapia pectoral derecho con extremo distal del catéter en la aurícula derecha.

Impresión diagnóstica:
Nódulo pulmonar en el LM, estable. Resto de examen sin otros hallazgos patológicos.